TC DE TÓRAX

DESCRIPCIÓN DE HALLAZGOS:
Árbol traqueo-bronquial principal permeable. Pulmones adecuadamente insuflados. No se observan focos de condensación ni nódulos de aspecto sospechoso. Escasas bandas atelectásicas subsegmentarias en ambos lóbulos inferiores. Superficies pleurales y pericardio sin alteraciones. Corazón de tamaño normal. Grandes vasos mediastínicos de trayecto y calibre normales. No se observan linfonodos mediastínicos aumentados de tamaño. Esófago levemente distendido, sin signos de perforación ni colecciones circundantes. Lesión lítica de 9 mm de diámetro, de bordes escleróticos, de aspecto aspecto no agresivo. Imagen nodular renal izquierda, parcialmente visualizada en este estudio. Esteatosis hepática.

IMPRESIÓN DIAGNÓSTICA:
Examen sin signos evidentes de perforación esofágica, cuerpo extraño metálico no visualizado. Imagen nodular renal izquierda, parcialmente visualizada. Evaluar dirigidamente. Esteatosis hepática.